Tomografía computada de tórax

Hallazgos:
Tráquea y bronquios de calibre normal, permeables. Lesión quística en lóbulo medio de 18 mm, sin cambios respecto a tomografía de abdomen previa. No se han agregado áreas de condensación. Nódulo de 3 mm en el segmento anterior de lóbulo superior derecho (imagen 109). No se observa derrame pleural. Corazón de tamaño normal. Arteria pulmonar de calibre conservado. Aorta de calibre y trayecto normal, con placas de ateroma calcificadas en el cayado. No se identifica adenopatías en mediastino ni axilares. No se identifica lesiones óseas.

Impresión:
Pequeño nódulo pulmonar derecho de naturaleza indeterminada. Ateromatosis aórtica.